Hallazgos: Árbol traqueo bronquial principal permeable. Parénquima pulmonar de estructura normal. Superficies pleurales sin alteración Corazón de tamaño normal. Aorta torácica con algunas calcificaciones parietales en cayado. Las medidas de aorta son las siguientes: SEGMENTO MEDIDA (mm) Anillo valvular 26 Región sinusal 41 Union sinotubular 35 Aorta ascendente proximal 35 Aorta ascendente distal 35 Cayado aortico 31 Istmo 35 Aorta descendente 27 Válvula aortica trivalva. Troncos supraaórticos sin anormalidad
Impresión: Dilatación leve de la raíz aortica.